Informe de TC de tórax

Hallazgos:
Árbol tráqueo-bronquial principal permeable. Secreción mucosa en lumen traqueal. Aorta con calcificaciones parietales, elongada, de calibre normal. Calcificación en válvula aortica, arterias coronarias y arteria braquiocefálica. La imagen nodular observada en tomografía corresponde a elongación del tronco braquiocefálico derecho. Arteria pulmonar principal mide 30 mm. Pulmones sin imágenes de condensación. Nódulo de 5 mm en el segmento superior del LSD y otro de 5 mm en el segmento anterior del LSI. Pequeños nódulos calcificados derechos. Imágenes reticulares con engrosamiento septal presente desde ápice, con aumento hacia las bases de predominio derecho, distribución periférica. Se asocia bronquiectasias por tracción en lóbulo medio y segmentos basales del lóbulo inferior. Presencia de opacidades en vidrio esmerilado en relación a engrosamiento septal. No se observa panalización. No se observa derrame pleural. No se observa linfonodos mediastínicos aumentados de tamaño. Corazón de tamaño normal. Pericardio sin alteraciones. Osteofitos en columna dorsal.

Impresión:
Signos de enfermedad intersticial con elementos de fibrosis. Pequeños nódulos pulmonares de naturaleza indeterminada. Ateromatosis aórtica y coronaria.